TOMOGRAFÍA COMPUTADA DE TÓRAX

HALLAZGOS:
Árbol tráqueo-bronquial principal permeable, con disminución del diámetro transversal de la traquea. Grandes vasos mediastínicos de trayecto y calibre normales, con algunas placas de ateroma parietales aorticas. Pulmones bien insuflados, sin imágenes de condensación. Pequeño nódulo pulmonar del lóbulo inferior izquierdo completamente calcificado, benigno. No se observa derrame pleural. No se observa linfonodos mediastínicos aumentados de tamaño. Corazón de tamaño normal. Derrame pericardico laminar. Esófago aumentado de calibre, con contenido liquido-gaseoso y cambios posquirúrgicos de esófago-entero anastomosis a nivel distal.

IMPRESIÓN:
Examen sin evidencias de diseminación macroscópica intratoracica de enfermedad de base. Ateromatosis aortica.